Informe de TC de tórax

Descripción de hallazgos:
Árbol traqueo bronquial principal permeable. Arteria subclavia derecha aberrante. Enfisema centrolobulillar y para septal moderado de predominio en los lóbulos superiores. Parénquima pulmonar sin focos de consolidación. Nódulo calcificado de 4 mm en el segmento anterior del lóbulo superior izquierdo. Opacidad lineal de 4 mm adosado a la cisura mayor del lóbulo del pulmón derecho. Dos nódulos de 2 y 3 mm en el segmento anterior del lóbulo inferior derecho. No se observa derrame pleural Numerosas linfonodos mediastínicos menores de 1 cm., no hay adenopatias Corazón de tamaño normal. No se observa derrame pericárdico.

Impresión:
Dos nódulos pulmonares de aspecto indeterminado en LID. Enfisema centrolobulillar y paraseptal.